TC de tórax

Hallazgos:
Examen técnicamente adecuado, con buena opacificación de la arteria pulmonar y sus ramas. No se observan defectos de llene en el árbol arterial pulmonar compatibles con trombos. Tronco de la arteria pulmonar de 29 mm de diámetro. Cámaras cardiacas de tamaño conservado, con relación VD/VI < 1. Ateromatosis calcificada de arterias coronarias. Aorta de calibre y trayecto conservados, leve ateromatosis aórtica. Disminución de tamaño de la condensación cavitada en el segmento apical del LSD, la cavidad en su interior actualmente mide 30 mm de diámetro (previo 50 mm), presenta contenido aéreo comunicada al bronquio apical para el lóbulo superior derecho. Persiste el severo engrosamiento bronquial de todo el lóbulo superior, asociado a engrosamiento septal liso interlobulillar. Han aumentado levemente focos de vidrio esmerilado principalmente en los segmentos superiores. Disminución de tamaño de los focos de condensación nodulares descritos en los segmentos anterior del LSD y en la periferia del lóbulo inferior izquierdo. Nódulos pulmonares bilaterales cambios significativos respecto al estudio previo. Ha aumentado el derrame pleural bilateral, actualmente moderado a severo con signos de estar loculado a izquierda. Catéter venoso yugular derecho con extremo distal en vena cava inferior. Se mantiene sin cambios pequeña adenopatía retrotraqueal de 8 mm, inespecífica. Esqueleto torácico sin lesiones infiltrativas evidentes. Secuelas traumáticas en los arcos costales 2º y 3º anteriores derechos.

Impresión:
Examen sin evidencias de tromboembolismo pulmonar. Disminución de tamaño de la condensación parcial cavitada del lóbulo superior derecho. Aumento del derrame pleural bilateral. Resto del estudio sin cambios significativos.